DESCRIPCIÓN DE HALLAZGOS:
Aorta torácica permeable y de calibre normal en todos sus segmentos, con diámetro máximo de 37 mm a nivel de la aorta ascendente.. No se identifican dilataciones aneurismáticas, signos de disección ni trombosis. Presenta placas ateromatosas calcificadas más abundantes en el cayado y segmento descendente. Vasos supraaórticos de calibre y trayecto normales, con placas hipodensas parcialmente calcificadas en origen de arteria subclavia izquierda, tronco braquiocefálico y arteria subclavia derecha. Vasos carotídeos comunes tortuosos. Extensas calcificaciones de vaso coronarios, con cambios postquirúrgicos de cirugía de revascularización miocárdica identificando puente Ao - CD y LIMA -DA. Suturas metálicas de esternotomía en línea media, continuas. Corazón aumentado de tamaño, con dilatación biauricular. El tronco la arteria pulmonar mide 36 mm. Leve reflujo de contraste hacia las venas suprahepáticas. Mala representación de las venas pulmonares inferiores, posiblemente por fenómenos de flujo. No se observan linfonodos mediastínicos aumentados de tamaño. Árbol traqueo-bronquial principal permeable. Focos de condensación de distribución predominante central y peribroncovascular en ambos lóbulos inferiores, en porciones posteriores de ambos lóbulos superiores, en língula y lóbulo medio, asociado a opacidades en vidrio esmerilado de similar distribución, con algunos pequeños focos en lóbulos superiores. Atelectasias bibasales. Leve engrosamiento del plano cisural y derrame pleural bilateral moderado a derecha y leve a izquierda. Nódulo calcificado en lóbulo inferior derecho, benigno. Esqueleto torácico sin lesiones infiltrativas evidentes. Hematoma de recto anterior derecho, con signos de sangrado reciente y signos de sangrado arterial activo.

IMPRESIÓN DIAGNÓSTICA:
Focos de condensación de predominio central y peribroncovasculares que impresionan en contexto de congestión pulmonar. Parece menos probable un origen inflamatorio infeccioso. Ateromatosis aorto-coronaria y de vasos supraaórticos, con cambios postquirúrgicos de revascularización miocárdica. Signos de hipertensión pulmonar. Cardiomegalia con signos de dilatación biauricular Derrame pleural bilateral moderado a derecha y leve a izquierda. Hematoma del recto anterior derecho, con signos de sangrado activo.